Antecedentes clínicos:
Neumonía de hospitalario, leucemia amiloide crónica en fase blástica.

Hallazgos:
Vía aérea principal permeable. No se observa focos de condensación. Engrosamiento septal liso y del intersticio axial bilateral de predominio en las bases pulmonares. No se observa nódulos sospechosos. Atelectasia parcial de los lóbulos inferiores, mayor a derecha. Leve derrame pleural bilateral, con escasas burbujas de gas a derecha. Grandes vasos mediastínicos de calibre conservado. Catéter yugular derecho con extremo distal en vena cava superior. Corazón de tamaño conservado. Mínima cantidad de líquido pericárdico. No se observa linfonodos mediastínicos menores de 10 mm. Esqueleto torácico sin lesiones destructivas. Hepatoesplenomegalia. Líquido libre peritoneal y laminar perihepático y periesplénico signos de edema del mesenterio.

Impresión:
Leve derrame pleural bilateral Signos de edema pulmonar.